HALLAZGOS:
Arteria pulmonar de adecuado calibre, permeable, sin imágenes endoluminales sugerentes de trombos. Aorta y vasos supraaórticos de calibre conservado y permeables. Leve Elongación del arco aortico Cavidades cardiacas sin alteraciones. No se observan linfonodos mediastínicos aumentados de tamaño. Calcificaciones de arterias coronarias. Esófago intratorácico sin alteraciones. Parénquima pulmonar de adecuada densidad, sin nódulos ni condensaciones. No se observa derrame pleural ni neumotórax. Foco de enostosis costal derecho

IMPRESIÓN:
Ateromatosis cálcica de arterias coronarias. Leve elongación del arco aortico